INFORME DE TC DE TÓRAX
HALLAZGOS: Árbol tráqueo-bronquial principal permeable. Grandes vasos mediastínicos de trayecto normal. Leve dilatación del tronco de la arteria pulmonar, mide 33 mm en la bifurcación. Restantes vasos de calibre normal. En ambos pulmones se identifican múltiples nódulos y masas con densidad de partes blandas, distribuidos al azar, bien definidos, de distintos tamaños, el mayor de 47 mm en el segmento medial del lóbulo inferior derecho, marginados por vidrio esmerilado. No se observa derrame pleural. Adenopatías mediastínicas subcarinales, de hasta 34 mm. Adenopatías hiliares bialterales, de hasta 23 mm a derecha. Corazón de tamaño normal.
IMPRESIÓN: Múltiples masas y nódulos pulmonares bilaterales hemorrágicos, asociadas a adenopatías hiliares y mediastínicas, que como primera posibilidad plantean una neoplasia diseminada.